Informe de TC de tórax
Descripción de hallazgos: Árbol tráqueo-bronquial principal permeable. Grandes vasos mediastínicos de trayecto y calibre normal. Pulmones bien insuflados, sin sombras de condensación. No se observa neumotórax. No se observa derrame pleural. No se observa linfonodos mediastínicos aumentados de tamaño. Corazón de tamaño normal. Fractura en la unión condrocostal de la 5°, 6° y 7° costilla derecha.
Impresión diagnóstica: Saluda